Hallazgos: Vía aérea central principal permeable. No se han agregado lesiones nodulares pulmonares ni imágenes de condensación. No se observa derrame pleural. Pericardio sin alteraciones. Grandes vasos mediastínicos de calibre y trayecto conservados. Corazón de tamaño normal. Troncos vasculares supraaórticos de calibre normales. No se identifican adenopatías en mediastino ni axilares. No se han agregado lesiones óseas destructivas. Cambios degenerativos de columna dorsal.
Impresión diagnóstica: Control de Tu de páncreas. Examen sin evidencias de diseminación al tórax.